Tomografía computada de tórax

Antecedentes clínicos:
Shock séptico en estudio, traqueobronquitis asociada a ventilación mecánica, drenajes pleurales.

Hallazgos:
Vía aérea principal permeable. Tubo traqueal con extremo distal a 44 mm de la carina. Derrame pleural derecho leve y moderado a izquierda, que determinan atelectasia parcial de los lóbulos inferiores. Engrosamiento septal liso bilateral asociado a opacidades peribroncovasculares en vidrio esmerilado, mayor en el lóbulo inferior derecho. No se reconoce focos de condensación categóricos. Opacidad nodular en el segmento apical del lóbulo superior derecho de 10 mm. Grandes vasos mediastínicos permeables y de calibre conservado. Calcificaciones parietales aórticas. Corazón de tamaño normal. No se observa derrame pericárdico. Linfonodos mediastínicos menores de 10 mm. Algunos linfonodos hiliares derechos hasta 13 mm. Sonda enteral avanzada a abdomen. Catéter yugular derecho con extremo distal en vena cava superior. Drenaje tipo pigtail en la región posterobasal del espacio pleural derecho. Esqueleto torácico sin lesiones infiltrativas.

Impresión:
Derrame pleural derecho leve y moderado izquierdo. Atelectasias bibasales. Signos de congestión pulmonar. Ateromatosis aórtica. Pequeñas adenopatías hiliares.